Descripción de hallazgos: Tráquea y bronquios permeables. Secreciones tráqueo-bronquiales. Signos de enfermedad pulmonar intersticial caracterizada por opacidades lineales e interfases irregulares de predominio cortical, periférico bilateral, asociado a bronquiectasias por tracción y panalización, de similares características que en estudio previo. No se observan focos de condensación ni nódulos. Grandes vasos mediastínicos de trayecto y calibre conservados. Corazón de tamaño normal. Pericardio sin alteraciones. Linfonodos hilares y mediastínicos de tamaño normal. No se observa derrame pleural. No se observa lesiones óseas destructivas. Hernia de Bochdalek en el lado izquierdo con contenido adiposo.
Impresión: Enfermedad pulmonar intersticial fibrosa relacionada a colagenopatía, sin cambios significativos al comparar con estudio previo.